TC de tórax

Hallazgos:
Tubo endotraqueal bien posicionado Presencia de secreciones mucosas bronquiales bilaterales, no oclusivas. Ha disminuido el neumotórax derecho y ha aparecido neumotórax izquierdo, ambos de leve cuantía. No observo desplazamiento de las estructuras mediastínicas.. Pulmones hipoinsuflados, presentan atelectasias parciales de ambos lóbulos inferiores. Nódulos sólidos subpleurales de hasta 5 mm en el segmento posterior del lóbulo superior derecho (imagen 46, 63, 80), con aspecto de linfonodos intraparenquimatosos. Nódulo sólido de 5 mm en segmento anterior del lóbulo superior derecho (imagen 119). Leve derrame pleural bilateral. Tubo de drenaje pleural derecho con extremo distal en tercio apical posterior de la cavidad pleural. No se identifican linfonodos mediastínicos mayores de 10 mm. Grandes vasos mediastínicos de trayecto conservado. Ateromatosis aórtica. Corazón de tamaño normal. Diminutas calcificaciones de los velos aórticos y anillo mitral. Catéter venoso central periférico derecho con extremo distal en vena cava superior. Catéter de hemodiálisis yugular derecho con extremo distal en vena cava superior. Catéter venoso central yugular izquierdo con extremo distal en vena innominada. Esqueleto torácico sin evidencia de lesiones infiltrativas. Cambios post quirúrgicos de esternotomía media con alambres metálicos, sin evidencia de colecciones mediastínicas. Sonda enteral con extremo distal en estómago.

Impresión diagnóstica:
Neumotórax bilateral, a izquierda de reciente aparición. Derrame pleural bilateral leve. Cambios postquirúrgicos de esternotomía media. Atelectasias parciales basales.